Tomografía computada de tórax

Antecedentes:
Neoplasia de mama. Control. Se dispone de informe de tomografía previa.

Hallazgos:
Tráquea y bronquios permeables. Incontables micronódulos pulmonares en las regiones medias y superiores, con patrón de distribución al azar, que miden entre 1 y 2 mm, bien definidos. No se observan nódulos mayores de 5 mm. No se observa engrosamiento peribroncovascular. Las cisuras de grosor conservado. No se identifican focos de condensación o derrame pleural. Bandas parenquimatosas de aspecto residual en las regiones medias. Linfonodos hiliares y mediastínicos de tamaño normal. Aorta torácica y arteria pulmonar de calibre conservado. Corazón de tamaño normal. Leve cantidad de líquido pericárdico. Ganglios cervicales inferiores y axilares de tamaño normal. Engrosamiento del plano cutáneo de la mama derecha Estructura ósea sin lesiones destructivas o infiltrativas.

Impresión diagnóstica:
Patrón micronodular bilateral de predominio superior. El contexto clínico puede sugerir una diseminación hematógena, pero la distribución superior plantea el diagnóstico diferencial con una enfermedad granulomatosa.